TC de tórax
Antecedentes clínicos: Shock séptico, status epiléptico no convulsivo, aumento de parámetros inflamatorios. Se cuenta con tomografía del 18 de enero de 2018.
Hallazgos: Vía aérea principal permeable. Tubo traqueal bien posicionado. Focos de condensación y vidrio esmerilado que comprometen los segmentos apicoposterior de lóbulo superior izquierdo, língula, lóbulo medio y los lóbulos inferiores, especialmente a derecha, además de vidrio esmerilado difuso de los lóbulos superiores. No se observa nódulos sospechosos. Leve derrame pleural bilateral. No se observa neumotórax. Grandes vasos mediastínicos permeables y de calibre normal. Corazón de tamaño normal, sin derrame pericárdico. No se observa adenopatías mediastínicas ni hiliares. Sonda enteral avanzada a abdomen. Catéter yugular derecho y epicutáneo derecho, con extremos en vena cava superior. No se observa lesiones óseas destructivas.
Impresión: Focos de condensación y vidrio esmerilado bilaterales, que pueden ser de origen inflamatorio - infeccioso o traducir distress respiratorio. Leve derrame pleural bilateral.